TC DE TÓRAX

HALLAZGOS:
Vía aérea principal permeable. Bronquiectasias cilíndricas en lóbulos superiores, lóbulo medio, língula y lóbulo inferior izquierdo. Foco condensación peribroncovascular en el lóbulo superior izquierdo, con retracción de la pleura y del parénquima adyacente, rodeado de pequeños micronódulos centrolobulillares y algunas imágenes satélite de relleno alveolar. Bandas atelectásicas en lóbulo medio, língula y lóbulos inferiores. Pequeño nódulo calcificado en lóbulo superior izquierdo, benigno. Nódulo subpleural de 4 mm en el segmento basal posterior del lóbulo inferior izquierdo. Nódulo de 4 mm en el segmento medial del lóbulo medio (imagen 181). No se observa derrame pleural. Grandes vasos mediastínicos de calibre conservado, con placas de ateroma calcificadas aórticas y en troncos supraaórticos. Corazón de tamaño normal. Calcificaciones coronarias. No se observa derrame pericárdico. Linfonodos mediastínicos menores de 10 mm, algunos parcialmente calcificados a nivel paratraqueal inferior. Pequeña hernia hiatal por deslizamiento. Tiroides aumentada de tamaño, heterogénea, con algunos nódulos hipodensos y calcificaciones. Esqueleto torácico sin lesiones infiltrativas. Hígado disminuido de tamaño, de bordes romos y contornos nodulares. Pequeñas imágenes quísticas en el cuerpo pancreático, la mayor de 6 mm.

IMPRESIÓN:
Foco de condensación del lóbulo superior izquierdo, posiblemente de origen TBC. No se posible descartar actividad por este método. Pequeños nódulos pulmonares bilaterales de naturaleza indeterminada. Bronquiectasias bilaterales. Ateromatosis aortocoronaria y de vasos supraaórticos. Bocio nodular. Signos de daño hepático crónico. Quistes pancreáticos.